Tomografía computada de tórax

Hallazgos:
Tráquea y bronquios principales permeables, con contenido mucoso en posición declive en tráquea distal, carina y bronquios principales. Pulmones adecuadamente insuflados. Opacidades en vidrio esmerilado y áreas de relleno alveolar difuso en el segmento basal anterior del lóbulo inferior izquierdo, asociado a engrosamiento bronquial. Nódulo calcificado en LSD de aspecto benigno. No se observan nódulos sospechosos mayores de 4 mm. Superficies pleurales y pericardio sin alteraciones. Corazón de tamaño normal. Grandes vasos mediastínicos de trayecto y calibre normales. Placas calcificadas en arco aórtico y porción descendente. Linfonodos mediastínicos prevasculares, para-aórticos y paratraqueales de hasta 6 mm. Esqueleto torácico sin lesiones traumáticas ni infiltrativas evidentes.

Impresión:
Foco de condensación basal izquierdo. Engrosamiento de las paredes bronquiales de aspecto inflamatorio-infeccioso Ateromatosis aórtica.